TC de tórax

Hallazgos:
Vía aérea principal permeable. No se observa focos de condensación. Impactaciones mucosas y tenues densidades nodulares centrolobulillares en el segmento superior del lóbulo inferior derecho, de aspecto inflamatorio de la vía aérea pequeña. Nódulos sólidos pulmonares bilaterales de 3 y 4 mm en los segmentos anterior del lóbulo superior derecho (109), anterior del lóbulo superior izquierdo (96) y en la língula (157); otros nódulos bilaterales calcificados, benignos. No se observa derrame pleural. Grandes vasos mediastínicos permeables y de calibre conservado. Placas de ateroma calcificadas parietales aórticas y en troncos supraaórticos. Corazón con leve dilatación de la aurícula izquierda. No se observa derrame pericárdico. Linfonodos mediastínicos e hiliares normales. Glándula tiroides aumentada de tamaño, con nódulos hipodensos bilaterales. Linfonodos mediastínicos normales. Tenue irregularidad de la cortical de la escápula izquierda, inespecífica.

Impresión diagnóstica:
Nódulos pulmonares bilaterales de naturaleza indeterminada. Bocio nodular. Ateromatosis aórtica.